TC DE TÓRAX

DESCRIPCIÓN DE HALLAZGOS:
Árbol tráqueo-bronquial principal permeable. Focos de relleno alveolar de segmentos basales bilaterales mayor a izquierda. Opacidades focales en vidrio esmerilado perifericas en lóbulos superiores. Leve derrame pleural bilateral algo mayor a izquierda, sin imágenes nodulares ni realce parietal. Linfonodos paratraqueales superiores e inferiores derechos e inferiores izquierdos de hastas 8 mm. Grandes vasos mediastínicos de trayecto y calibre normal. Placas ateromatosas aórticas calcificadas. Vía venosa con extremo en vena cava superior. Corazón de tamaño normal. Nódulo hipodenso de 11 mm en lóbulo tiroideo derecho. Sonda enteral con extremo avanzado a estómago.

IMPRESIÓN:
Condensaciones bibasales mayor a izquierda y opacidades en vidrio esmerilado de probable origen inflamatorio-infeccioso. Leve derrame pleural bilateral. Ateromatosis aórtica. Nódulo tiroideo derecho.